Antecedentes: Sospecha de neumonía complicada.
Hallazgos: Árbol traqueobronquial principal permeable. Opacidades de relleno alveolar - Atelectasia del lóbulo medio, del lóbulo inferior derecho, y de los segmentos basales a izquierda. No se observan nódulos mayores de 6 mm. Moderado derrame pleural derecho, con densidad líquida, de paredes discretamente engrosadas y captantes de contraste, de bordes convexos, sugerentes de loculación. Pericardio sin alteraciones. Corazón de tamaño conservado. Grandes vasos mediastínicos de calibre y trayecto conservados. No se identifican linfonodos mediastínicos aumentado de tamaño. Esqueleto torácico sin lesiones de aspecto agresivo. Espondilosis dorsal.
Impresión: Opacidades de relleno alveolar - Atelectasia del lóbulo medio, lóbulo inferior derecho y de los segmentos basales a izquierda, asociado a derrame pleural derecho con características de loculación.